DESCRIPCIÓN DE HALLAZGOS:
Tráquea y bronquios principales permeables. Bronquiectasia cilíndrica en lóbulo medio, y lóbulo inferior derecho. Areas de menor densidad del parénquima en el segmento superior de ambos lóbulos inferiores, y en lóbulos superiores. Pequeño foco de aumento de la densidad en vidrio esmerilado de aspecto nodular en el segmento anterior del lóbulo superior derecho de 6 mm. No observo áreas de condensación. Aorta torácica de calibre normal, con calcificación parietal del arco y segmento ascendente, también hay calcificación coronaria. Corazón de tamaño normal. No observo alteración pericárdica. No hay adenopatías mediastínicas. Esófago torácico de características normales.

IMPRESIÓN:
Los hallazgos sugieren una alteración difusa de la vía aérea caracterizado por algunas bronquiectasias y áreas de atrapamiento aéreo. Nódulo en vidrio esmerilado en lóbulo superior derecho que se sugiere controlar con tomografía computada en 3 meses. Ateromatosis aorto-coronaria.